Informe de TC de tórax
Descripción de hallazgos: Vía aérea principal permeable. Con escasas secreciones traqueales. Pequeño traqueocele posterolaterales derechos. Bronquiectasias cilíndricas en língula inferior y en menor medida en lóbulo medio. Bandas parenquimatosas de aspecto fibrocicatricial, parcialmente calcificadas, asociado a bronquiectasias por tracción, de predominio en el lóbulo superior derecho. No se observan focos de condensación. Nódulo sólido con gruesas calcificaciones en el segmento basal posterior del lóbulo inferior derecho de 8 mm (imagen 166), benigno. Nódulo sólido de 5 mm en el segmento superior de la língula (imagen 122). Otros pequeños nódulos calcificados bilaterales, benignos. Superficies pleurales sin alteraciones. Corazón de tamaño normal. Calcificaciones coronarias. Stent en territorio coronario izquierdo. Pericardio fino. Dilatación de la aorta ascendente hasta 40 mm. Tronco de la arteria pulmonar mide 26 mm. Placas de ateroma cálcicas en la pared aórtica y de vasos supraaórticos. Linfonodo prominente epipericárdico derecho de 6 mm. No se observan otros linfonodos aumentado de tamaño. Pequeña hernia de Bochdalek izquierda, no complicada. No se observa lesiones óseas de aspecto agresivo. Cambios degenerativos multisegmentarios de la columna dorsal, con leve acuñamiento anterior del cuerpo vertebral T12.
Impresión: Nódulo de la língula de naturaleza indeterminada. Bronquiectasias bilaterales. Cambios fibrocicatriciales bilaterales de predominio en el lóbulo superior derecho. Dilatación de la aorta ascendente. Ateromatosis aortocoronaria y supraaórtica.